Informe de TC de tórax

Descripción de hallazgos:
Árbol tráqueo-bronquial principal permeable. Grandes vasos mediastínicos de trayecto normal. La vena ácigos es prominente mide 22 mm, secundario a vena cava inferior interrumpida. Pulmones bien insuflados, sin imágenes de condensación. No se observan nódulos sospechosos Banda atelectásica en el segmento medio del lóbulo medio. No se observa derrame pleural. No se observa linfonodos mediastínicos aumentados de tamaño. Corazón de tamaño normal.

Impresión:
Examen sin hallazgos de diseminación secundaria.